TC de tórax
Descripción de hallazgos: Tráquea y bronquios principales permeables. No se observa imágenes sugerentes de condensación, neumotórax ni derrame pleural. Pequeños nódulos pulmonares bilaterales, de pequeño tamaño, que no han presentado variaciones de tamaño. El de mayor tamaño, ubicado en el segmento lateral del lóbulo medio, mide 4mm. No se identifica aparición de nuevos nódulos pulmonares. Superficies pleurales y pericardio sin alteraciones. Corazón de tamaño normal. Grandes vasos mediastínicos de trayecto y calibre normales. Escasas calcificaciones parietales en los vasos supraaórticos. Leve dilatación de arterias bronquiales desde la aorta descendente proximal. No se observa linfonodos mediastínicos aumentados de tamaño. Pequeños nódulos hipodensos tiroideos bilaterales. Cambios degenerativos y focos de enostosis en columna dorsal. Hipercifosis dorsal. Acuñamiento de cuerpos vertebrales D12 y L1, sin cambios. Pequeñas hernias diafragmáticas posteriores, con contenido adiposo, sin signos de complicación. Reservorio de quimioterapia en hemitórax derecho con extremo distal de catéter insinuado en aurícula derecha.
Impresión diagnóstica: Nódulos pulmonares bilaterales de pequeño tamaño, sin cambios. Pequeños nódulos tiroideos. Acuñamientos vertebrales dorsolumbares.